Tomografía computada de tórax

Hallazgos:
Extensas calcificaciones en arteria coronaria descendente anterior, con compromiso de la primera rama diagonal y en el segmento proximal de la arteria circunfleja. El índice de Agatston fue de 470 UA (p 75). Aumento de tamaño de la aurícula izquierda. Calcificaciones en el anillo valvular mitral. Leve cantidad de líquido pericárdico. Aumento de calibre de la aorta ascendente hasta 42 mm. Placas ateromatosas calcificadas en arco, aorta descendente y troncos supraaórticos. El tronco de la arteria pulmonar mide 32 mm. Linfonodos mediastínicos de tamaño normal, algunos de ellos calcificados. Vía aérea principal permeable. No se observa focos de condensación. Opacidades pulmonares bilaterales en reticulares y en vidrio esmerilado, de predominio periférico y basal, asociadas a bronquiectasias y bronquiolectasias por tracción. No se observa panalización. Pequeñas calcificaciones pulmonares en la periferia de los lóbulos inferiores. No se observa derrame pleural. Hernia hiatal por deslizamiento. Imágenes focales hepáticas hipodensas, la mayor de 7 mm en el segmento IV B, posiblemente quísticas. Quistes renales izquierdos, el mayor de ellos lobulado y con algunas calcificaciones.

Impresión:
Enfermedad ateromatosa coronaria con índice de Agatston de 470 UA (riesgo alto). Dilatación de aorta ascendente y de aurícula izquierda. Ateromatosis cálcica aórtica y de troncos supraaórticos. Aumento de calibre de arteria pulmonar, hallazgo que pudiera traducir cierto grado de hipertensión pulmonar. Enfermedad pulmonar difusa con elementos de fibrosis, con patrón de posible UIP. Quiste complejo renal izquierdo.